Hallazgos:
Árbol traqueo-bronquial principal permeable. Lesión nodular adyacente al mediastino calcificada con componente de partes blandas en el LSI, segmento lingular (imagen 169), de mayor tamaño que estudio previo, mide 34 x 30 mm (antes 32 x 29 mm). Nódulo pulmonar con calcificación central y componente de partes blandas adyacente en la cisura izquierda (imagen 84) de mayor tamaño, mide 22 x 10mm (antes 16 x 6 mm). Nódulo 3 mm calcificado subpleural en LII segmento basal lateral (imagen 181), de mayor tamaño y con mayor componente de partes blandas que estudio previo. Nódulo de 9 mm en el segmento anterior del LSD (imagen 136), de mayor tamaño. Otro nódulo en LID segmento superior (imagen 168), sin cambios. No se observa nuevos nódulos pulmonares. No se observa derrame pleural ni pericárdico. Corazón de tamaño normal. Grandes vasos mediastínicos de trayecto y calibre normales. Leve dilatación de arterias bronquiales. No se observa adenopatías mediastínicas. Reservorio de quimioterapia en la región pectoral derecha con extremo distal en vena cava superior. Gran hernia hiatal, sin cambios. Esqueleto torácico sin lesiones infiltrativas.

Impresión:
Nódulos pulmonares bilaterales, de mayor tamaño que en estudio previo. Gran hernia hiatal, sin cambios.